HALLAZGOS: Derrame pleural bilateral, que ha aumentado con respecto a estudio previo. Hay engrosamiento lineal de la pleura, sin masa pleural definida. Vía aérea central permeable. Pulmones poco insuflados con atelectasia pasiva compresiva de lóbulos inferiores. Se ha hecho más evidente engrosamiento difuso de los septos interlobulillares y del intersticio axial. En mediastino no observo adenopatías. Corazón y grandes vasos de calibre y trayecto normales. No se demostró lesión ósea destructiva. Reservorio subcutáneo pared torácica superior derecha con extremo de catéter en vena cava superior.
IMPRESIÓN: Aumento de derrame pleural bilateral y engrosamiento intersticial pulmonar con respecto tomografía previa.